Informe de TC de tórax

Descripción de hallazgos:
Examen técnicamente adecuado, con buena opacificación de la arteria pulmonar y sus ramas. No se observan defectos de llene en el árbol arterial pulmonar compatibles con trombos. Tronco de la arteria pulmonar de 22 mm de diámetro. Cámaras cardiacas de tamaño conservado, con relación VD/VI < 1. Grandes vasos mediastínicos sin alteraciones. No se observan linfonodos mediastínicos aumentados de tamaño. Superficies pleurales y pericardio sin alteraciones. Árbol traqueo-bronquial principal permeable. Pulmones adecuadamente insuflados, sin imágenes de condensación ni nódulos sospechosos. Pequeño nódulo calcificado lóbulo superior izquierdo, benigno. Esqueleto torácico sin lesiones infiltrativas ni destructivas evidentes. En segmentos visibles del abdomen se identifica una lesión nodular de 20 mm de diámetro axial máximo y 32 UH, localizado entre la glándula suprarrenal izquierda y el bazo, que pudiera ser de origen suprarrenal o un bazo accesorio.

Impresión:
Examen sin evidencias de tromboembolismo pulmonar.